TC de tórax
Descripción de hallazgos: Sospecha de neumonía por Covid 19. Hallazgos. Vía aérea principal permeable. Focos de vidrio esmerilado periféricos en lóbulos superiores y lóbulo medio, algunos de morfología redondeada, en la língula y en los lóbulos inferiores se asocian a focos de condensación periféricos, mayores en los segmentos basales. No se observa derrame pleural. Grandes vasos mediastínicos de calibre conservado. Calcificaciones parietales aórticas. Corazón de tamaño normal, calcificaciones en arterias coronarias. No se observa derrame pericárdico. Tampoco se observaron adenopatías. Pequeña calcificación en glándula suprarrenal derecha, inespecífica. Disminución difusa de la densidad hepática, compatible con esteatosis. Sin lesiones óseas de carácter agresivo.
Impresión: Hallazgos pulmonares altamente sugerentes de neumonía por Covid 19. Ateromatosis aortocoronaria.